TC DE TÓRAX

HALLAZGOS:
Arbol traqueo y bronquial principal permeables. No se observan imágenes de condensaciones ni nódulos. Leves cambios cicatriciales en el LSD. Opacidad en vidrio esmerilado en segmento posterior del lóbulo inferior derecho, en relación a osteofito marginal de vértebra torácica adyacente. Nódulo de 4 mm en el LII, de menor diámetro que en el estudio anterior, medía 6 mm. Superficie pleural sin alteración. Derrame pericárdico leve. Corazón de tamaño normal. Grandes vasos mediastínicos de trayecto y calibre normales. El tronco de la arteria pulmonar mide 22 mm. La raíz de la aorta mide 32 mm. No se observan linfonodos hiliares o mediastínicos aumentados de tamaño. No se observan lesiones óseas destructivas.

IMPRESIÓN DIAGNÓSTICA:
Nódulo pulmonar en el LII, de menor tamaño que en estudio anterior. Derrame pericardico leve, sin cambios.